TC de tórax
Antecedentes: Sepsis de foco no precisado. Artritis séptica de cadera izquierda. Se compara con examen de 29/09/18.
Descripción de hallazgos: Árbol traqueo-bronquial principal permeable. Importante regresión de los focos de relleno alveolar y vidrio esmerilado de los lóbulos superiores y medio, visualizados en estudio anterior. Actualmente son de menor tamaño y densidad. No han aparecido nuevos focos de condensación. No se identifica nódulos de carácter sospechoso. No se observa derrame pleural ni pericárdico. Grandes vasos del mediastino sin cambios. Corazón de tamaño aumentado. No se observa adenopatías. Focos de osteólisis en la plataforma superior de T6 asociado y fracturas costales posteriores y de los elementos posteriores vertebrales, sin cambios. Clavos y tornillos de osteosíntesis en columna dorsal, a nivel de T5 el tornillo derecho impresiona improntar la pared posterior de la tráquea. El resto de los elementos de osteosíntesis no presentan cambios significativos de posición.
Impresión diagnóstica: Importante regresión del compromiso intersticio - alveolar bilateral conocido. Resto sin cambios significativos.